Informe de TC de tórax

Hallazgos:
Árbol traqueo bronquial principal permeable. En el segmento posterior del lóbulo superior derecho persiste una masa de densidad heterogénea, que mide 5,1 cm de diámetro principal, presenta finas calcificaciones en su espesor. Al estudio angiográfico se demostró irrigación a través de una arteria bronquial derecha, aumentada de calibre. En el limite entre los segmentos basales posterior y lateral del lóbulo inferior derecho persiste también una imagen ramificada, con áreas hiperdensas y que se rodea de parénquima pulmonar hiperlúcido compatible con un broncocele. Bronquiectasias del lóbulo inferior derecho. No observo derrame pleural. Aorta y arteria pulmonar de calibre normal. No observo linfonodos mediastínicos mayores de 10 mm. Finas calcificaciones en la aorta. No hay alteraciones en el pericardio.

Impresión:
Masa del lóbulo superior derecho sin variaciones respecto a controles previos, broncocele y bronquiectasias en el lóbulo inferior derecho, sin variación.